TC DE TÓRAX

HALLAZGOS:
Tráquea y bronquios principales permeables, secreciones ocupando parcialmente el bronquio izquierdo. Pulmones poco insuflados, presentando atelectasia subsegmentarias en ambos lóbulos inferiores. Engrosamiento difuso de las paredes bronquiales. Atenuación heterogénea del parénquima pulmonar con áreas de menor atenuación y vascularización, parcheadas en ambos lóbulos. Corazón globalmente aumentado de tamaño, crecimiento biauricular, más marcado en la aurícula izquierda. Calcificación severa de la aorta torácica y arterias coronarias. Esófago torácico dilatado, con contenido alimentario. Cambios degenerativos disco vertebrales dorsales.

IMPRESIÓN:
Alteración difusa de la vía aérea con patrón de bronquiolitis obliterativa. Ateromatosis aortocoronaria. Cardiomegalia global, crecimiento de aurícula izquierda. Leve dilatación y contenido alimentario en el esófago, sugerente de un trastorno motor. Derrame pleural bilateral, de leve cuantía.